TC de tórax

Hallazgos:
Examen técnicamente adecuado, con buena opacificación de la arteria pulmonar y sus ramas. No se observan defectos de llene en el árbol arterial pulmonar compatibles con trombos. Cámaras cardiacas de tamaño conservado sin signos de sobrecarga de cavidades derechas. Tronco de la arteria pulmonar sin cambios de calibre. Resto del examen sin variaciones.